Tomografía computada de tórax

Hallazgos:
Examen técnicamente adecuado, con buena opacificación de la arteria pulmonar y sus ramas. No se observan defectos de llene en el árbol arterial pulmonar compatibles con trombos. Las arterias para segmento anterior del lóbulo superior izquierdo y en la língula se identifican de menor calibre y con algunos defectos de llene excéntricos, compatible con trombo no reciente. Tronco de la arteria pulmonar de 26 mm de diámetro. Cámaras cardiacas de tamaño conservado, con relación VD/VI < 1. Aorta y calibre normal, con placas de ateroma parcialmente calcificadas. Calcificación del plano valvular aórtico y de las arterias coronarias. Reservorio quimioterapia con extremo distal en la vena cava superior. Adenopatías paraaórticas e hiliares izquierdas de mayor tamaño midiendo actualmente hasta 32 y 54 mm respectivamente. Pericardio sin alteraciones. Árbol traqueo-bronquial principal permeable. Menor volumen del lóbulo superior izquierdo, identificando masa de aspecto neoplásico, con bordes mal definidos, que compromete el segmento anterior y lingular superior, de base de base pleural, mide aproximadamente 57 x 71 x 46 mm en sus diámetros transverso, anteroposterior y longitudinal respectivamente, esta masa contacta y estenosa los bronquios y vasos para dichos segmentos, determinando la presencia de atelectasia hacia distal, presenta en su espesor también imagen calcificada nodular de 6 mm, sin cambios. La masa antes descrita también contacta en la superficie pleural, con aparente compromiso extra pulmonar del plano muscular intercostal. No hay cambios significativos de las lesiones líticas destructivas del aspecto anterior del sexto arco costal derecho, del séptimo y octavo cuerpo vertebral con fractura y pérdida de la altura de dichos cuerpos vertebrales, con compromiso del muro posterior y componente partes blandas asociados. Hemangioma del sexto cuerpo vertebral sin cambios.

Impresión:
Examen sin evidencias de tromboembolismo pulmonar agudo. Signos de tromboembolismo pulmonar crónico lingular y para el segmento anterior del lóbulo superior izquierdo. Masa de aspecto neoplásico del lóbulo superior izquierdo, de base pleural, con compromiso del plano muscular intercostal. Adenopatías paraaórticas e hiliares izquierdas y lesiones óseas de aspecto metastásico.